Tomografía computada de tórax
Descripción de hallazgos: Se obtuvo buena representación de la aorta y sus ramas mediante la inyección de medio de contraste endovenoso con técnica angiográfica. La aorta es de calibre normal, sin alteraciones parietales, en particular no observo hematoma intramural ni flap de disección. Placa ateromatosa calcificada en el arco aórtico, sin signos de complicación. Troncos supra-aórticos de calibre normal. Arteria pulmonar de calibre normal. Esófago torácico de características normales. Corazón de tamaño normal. En forma incidental a nivel del abdomen se demuestra la vesícula disminuida de tamaño con imágenes hiperdensas en su interior compatible con Colelitiasis y cambios esclero atróficos. Árbol traqueo bronquial principal permeable. Parénquima pulmonar con fenómenos hipoventilatorios, sin nódulos ni masas.
Impresión diagnóstica: Sin evidencias de disección aórtica ni trombo-embolismo pulmonar. Colelitiasis.